Descripción de hallazgos: Árbol tráqueo-bronquial principal permeable. Grandes vasos mediastínicos de trayecto y calibre normal. Aorta ascendente mide 31mm, descendente mide 25 mm y tronco de arteria pulmonar mide 26mm. Pulmones bien insuflados, sin imágenes de condensación. Presenta múltiples nódulos menores de 3 mm de distribución sub pleural y también peribroncovascular y predominio en lóbulos superiores. Cicatriz y línea de sutura basal derecha. No se observa derrame pleural. Adeopatías mediastínicas no calcificadas, paratraqueales superiores e inferiores de hasta 20 mm. aumentados de tamaño. Corazón de tamaño normal.
Impresión diagnóstica: Los hallazgos descritos en parénquima pulmonar junto con las adenopatías son compatibles con el diagnóstico de silicosis, principal diagnostico diferencial lo constituye la sarcoidosis.